Informe de TC de tórax

Descripción de hallazgos:
Traquea y bronquios principales permeables. Examen limitado por artefacto de movimiento respiratorio. En la región central del lóbulo superior derecho se confirma una opacidad pulmonar mal delimitada, de relleno alveolar, que mantiene el patrón de vasos pulmonares en su interior, sin interrupción de dichos trayectos y que no ha estado presente en estudio previo, la lesión se ve marginada por aumento de la densidad de parénquima en vidrio esmerilado. Persiste derrame pleural bilateral, de leve mayor cuantía, aunque sin realce de las hojas pleurales ni signos de loculación. Corazón se ve aumentado de tamaño, los grandes vasos del mediastino son de calibre normal, existiendo moderada calcificación del arco aórtico y las arterias coronarias. Vía venosa subclavia izquierda, con extremo distal en vena cava superior. Esófago torácico de calibre conservado, con imagen de una sonda en su interior.

Impresión:
Opacidad de relleno alveolar de lóbulo superior derecho, compatible con foco de neumonia. Cardiomegalia. Moderado derrame pleural bilateral, de leve mayor cuantía con respecto a estudio previo, determina atelectasia pasiva de segmentos basales de lóbulos inferiores. Adenopatías mediastínicas de aspecto reactivo. Ateromatosis aortocoronaria.